Tomografía computada de tórax
Hallazgos: Traquea y bronquios permeables, de calibre conservado. Derrame pleural bilateral leve a moderado, mayor a derecha, sin evidentes cambios inflamatorios de la pleura. Atelectasia pasiva en los lóbulos inferiores. No se observan nódulos pulmonares sospechosos. Grandes vasos del mediastino de trayecto y calibre conservado. Corazón de tamaño normal. leve derrame pericárdico. Linfonodos hiliares y mediastínicos normales. Linfonodos axilares prominentes. No se observan lesiones óseas destructivas.
Impresión: Derrame pleural bilateral mayor a derecha. Atelectasia en los lóbulos inferiores asociado al derrame. Leve derrame pericárdico.